TC DE TÓRAX
HALLAZGOS: Examen técnicamente adecuado, con buena opacificación de la arteria pulmonar y sus ramas principales. No se observan defectos de llene en el árbol arterial pulmonar compatibles con trombos. Tronco de la arteria pulmonar mide 23 mm de diámetro. Cámaras cardiacas de tamaño conservado, con relación VD/VI < 1. Grandes vasos mediastínicos de calibre y trayecto conservados. Pericardio sin alteraciones. No se observa derrame pleural. Árbol traqueo-bronquial principal permeable. No se observan imágenes de condensación ni nódulos mayores de 5 mm. Opacidad nodular en segmento ápico posterior del lóbulo superior izquierdo de 3mm (imagen 108), no presente en estudio previo. Densidad periférica en el segmento basal posterior del lóbulo inferior derecho, de morfología en banda y densidad homogénea, con el aspecto de atelectasia. También se observan otras finas bandas atelectásicas bilaterales. No se observan linfonodos mediastínicos mayores de 10 mm. Esqueleto torácico sin lesiones destructivas ni infiltrativas evidentes.
IMPRESIÓN DIAGNÓSTICA: Examen sin evidencias de tromboembolismo pulmonar. Pequeña opacidad en banda basal derecha, que impresiona ser de origen atelectásico. Considerar control según evolución clínica. Nódulo pulmonar en lóbulo superior izquierdo no presente estudio previo, de naturaleza indeterminada.